Tomografía computada de tórax
Hallazgos: Examen con adecuada opacificación de la arteria pulmonar y sus ramas, sin identificarse defectos de llenado compatibles con trombos. El tronco de la arteria pulmonar es de calibre normal. Aorta y vasos supraaórticos permeables y de calibre normal, con ateromatosis. Corazón de tamaño normal, con relación VD/VI menor a 1. Calcificaciones en arterias coronarias. No se identifica derrame pericárdico. Derrame pleural laminar bilateral. No se observan linfonodos mayores de 10 mm. Vía aérea principal permeable, con secreciones traqueales. Leve enfisema paraseptal y trazas de enfisema centroacinar, sin cambios. No se observan focos de condensación. Bandas parenquimatosas en língula y lóbulos inferiores, sin variaciones. Estabilidad de tamaño y número de los nódulos pulmonares sólidos bilaterales, el mayor mide 14 mm y se ubica en el segmento basal posterior del lóbulo inferior derecho (imagen 272). Leve engrosamiento septal liso pulmonar bilateral y del intersticio axial. No se observan lesiones óseas de aspecto agresivo. Fractura con acuñamiento anterior del cuerpo vertebral T5, sin cambios. Lesiones quísticas hepáticas de hasta 21 mm y esplenomegalia, sin cambios.
Impresión: Examen sin evidencia de tromboembolismo pulmonar. Estabilidad de los nódulos pulmonares bilaterales. Algunos signos de edema intersticial pulmonar. Enfisema pulmonar. Ateromatosis aortocoronaria.